TC de tórax

Descripción de hallazgos:
Conglomerado de adenopatias mediastínicas paratraqueales derechas conformando una masa de aproximadamente 10 x 10 x 7 cm. que determina compresión de vena cava superior y troncos venosos. Hacia caudal engloba las estructuras bronquiales y vasculares del hilio, sin obliterarlas, salvo el tronco anterior de la arteria pulmonar. El intersticio axial peribroncovascular y periférico del lóbulo superior derecho se observa engrosado, lo que puede ser secundario a extensión tumoral o bloqueo linfático. Adenopatías axilares bilaterales. No se observan defectos de llene sugerentes de trombos en arteria pulmonar ni ramas segmentarias. Arteria pulmonar a nivel de la bifurcación de calibre normal. Lesión focal bien delimitada con base pleural en el segmento superior del LID sugerente de compromiso pulmonar de patología de base. Escaso enfisema paraseptal bilateral en lóbulos superiores. No se observa derrame pleural. Placa pleural calcificada en el lóbulo superior izquierdo. Esclerosis del cuerpo vertebral D1.

Impresión:
Masa en mediastino medio compatible con conglomerado de adenopatías, compatible con sindrome linfoproliferativo.. Estenosis crítica de vena cava superior y del tronco venoso derecho Enfisema paraseptal en lóbulos superiores.